Hallazgos:
Adecuada opacificación de la arteria pulmonar y de sus ramas principales, no identificando defectos de llene en el árbol arterial pulmonar sugerentes de tromboembolismo pulmonar. Corazón de tamaño normal, con adecuada relación de las cámaras ventriculares. Tronco la arteria pulmonar de 28 mm. Aorta torácica de calibre normal, con placas ateromatosas calcificadas. Calcificaciones coronarias. Pericardio fino, sin derrame. No se aprecia derrame pleural. Vía aérea central principal permeable. Focos de opacidad en vidrio esmerilado bilateral que comprometen todos los lóbulos pulmonares. Hacia los lóbulos superiores se aprecian focos de distribución peribroncovascular y en menor medida periféricos, predominando estos últimos hacia el aspecto posterior y en zonas medias. Los lóbulos inferiores muestran leve disminución de volumen, opacidades en vidrio esmerilado peribroncovasculares y periféricas, y algunas bandas parenquimatosas paralelas a la superficie pleural en base izquierda. Adenopatía hiliar derecha de 11 mm. El resto de linfonodos mediastínicos e hiliares miden menos de 10 mm. Esqueleto torácico sin lesiones agresivas evidentes. Foco de enostosis en el 5º arco costal derecho. Hernia hiatal por deslizamiento.

Impresión:
Estudio sin signos de tromboembolismo pulmonar. Compromiso pulmonar multifocal con opacidades en vidrio esmerilado, sospechoso de neumonía covid 19. Ateromatosis aórtica y coronaria. Hernia hiatal. Adenopatía hiliar derecha.